HALLAZGOS: Aorta torácica de calibre y trayecto conservados. El diámetro de la raíz aórtica de 36 mm a nivel de los senos. La aorta ascendente tubular mide 36 mm. El arco aórtico mide 28 mm en segmento trasverso. La aorta descendente proximal mide 26 mm, y en la unión toracoabdominal 22 mm. Mínima ateromatosis aórtica. No se identifican disección, úlcera penetrante, ni hematomas intramurales. Tronco de la arteria pulmonar mide 22 mm de diámetro. Corazón de tamaño normal. Pericardio fino. Tráquea y bronquios principales permeables. No se observan focos de condensación pulmonares ni nódulos sospechosos. Superficies pleurales sin alteraciones. No se observan linfonodos aumentados de tamaño. Esqueleto tóracico sin lesiones traumáticas ni destructivas. Tiroides aumentada de tamaño. Pequeña hernia hiatal con ascenso del fondo gástrico.
IMPRESIÓN DIAGNÓSTICA: Leve ateroma, no se observa disección ni dilatación de la aorta torácica. Pequeña hernia hiatal. Bocio difuso.